Informe de TC de tórax
Descripción de hallazgos: Árbol tráqueo-bronquial principal permeable. Grandes vasos mediastínicos de trayecto y calibre normal. Área hipodensa en segmento basal anteromedial izquierdo de 5.1 x 3.9 cm en sus diámetros mayores asociado a derrame pleural masivo y compromiso nodular de pleura mediastinica ipsilateral, de aspecto secundario. Adenopatías mediastinicas en ventana aortopulmonar de 11 mm en su diámetro menor y en hilio derecho de 11 mm de diametro menor. Linfonodos prevasculares y paratraqueales derechos. Engrosamiento septal e infiltrado intersticial peribroncovascular focal en segmento superior del lóbulo inferior derecho y en segmento medial del lóbulo medio derecho, compatibles con linfangitis carcinomatosa. Corazón de tamaño normal.
Impresión: Neoplasia pulmonar izquierda con signos de linfangitis carcinomatosa en pulmón derecho.